Informe de TC de tórax

Hallazgos:
Vía aérea principal permeable. No se observa foco de condensación ni nódulos mayores de 4 mm. Escasas imágenes de impactación mucosa bronquial. Superficies pleurales lisas. No hay derrame pleural. Corazón de tamaño normal. Grandes vasos del mediastino de calibre normal. No se observa adenopatías mediastínicas. Esqueleto torácico sin lesiones destructivas.

Impresión:
Sin hallazgos de significado patológico.